TC de tórax
Antecedentes clínicos: Neoplasia de colon. Se compara con tomografía de abril de 2019.
Hallazgos: Tráquea y bronquios permeables. Persiste la opacidad nodular en la base hemitórax izquierdo sin cambios de morfología ni tamaño. No han aparecido nódulos pulmonares. Opacidad triangular superior derechacompatible con un linfonodo cisural, sin cambios. Superficies pleurales normales. Aorta torácica y arteria pulmonar de calibre conservado. Vía venosa con extremo en aurícula derecha. Corazón de tamaño normal. Linfonodos hiliares y mediastínicos sin alteraciones. Nódulos tiroideos sin variaciones Estructura ósea sin lesiones.
Impresión diagnóstica: Examen sin hallazgos sugerentes de diseminación en el tórax y sin cambios al comparar con estudio anterior.